Descripción de hallazgos:
Traquea y bronquios principales permeables y de calibre normal. En el lóbulo inferior izquierdo se observa un foco de condensación que se asocia a las opacidades nodulares centrolobulillares y engrosamiento de paredes bronquiales. También en el lóbulo inferior derecho y en el lóbulo superior izquierdo se observan nódulos centrolobulillares algunos con morfología de árbol en brote. Superficies pleurales normales. Ateromatosis aórtica. Elongación de tronco supra-aórticos. Corazón de tamaño normal. Ateromatosis de arterias coronarias. No se observan linfonodos hiliares o mediastínicos aumentados de tamaño. Hernia hiatal gigante con gran parte del estómago contenido en el tórax. El esófago presenta contenido líquido y gas en su interior. Su pared es fina.

Impresión diagnóstica:
Los hallazgos observados en el parénquima pulmonar impresionan corresponder a un compromiso inflamatorio- infeccioso. Gran hernia hiatal. Ateromatosis aórtica y de arterias coronarias.